Tomografía computada de tórax

Descripción de hallazgos:
Árbol traqueo-bronquial principal permeable. Pulmones adecuadamente insuflados, sin imágenes de condensación ni nódulos mayores de 4 mm. Leve enfisema de predominio paraseptal lingular y de segmentos apical y apico-posterior. Pequeñas áreas reticulares y de vidrio esmerilado subpleurales basal derecha y lingular. Superficies pleurales y pericardio sin alteraciones. Corazón de aumentado de tamaño. Calcificaciones coronarias. Calcificación parcial de músculos papilares. Grandes vasos mediastínicos de trayecto y calibre normales. Ateromatosis aortica calcificada. No se observan linfonodos mediastínicos mayores de 10 mm de diámetro menor. Esqueleto torácico sin lesiones traumáticas ni infiltrativas evidentes. Espondilosis dorsal multisegmentaria. Colelitiasis.

Impresión diagnóstica:
Cardiomegalia. Calcificaciones ateromatosas aorticas y coronarias. Leve enfisema paraseptal lingular y de lóbulos superiores. Colelitiasis.